Hallazgos: Árbol traqueo bronquial principal permeable. Grandes vasos mediastínicos de trayecto y calibre normal. En región basal posterior derecha se identifican estructuras ramificadas centro lobulillares compatibles con árbol en brote. No observa derrame pleural. No se observa derrame pericárdico. Cámaras cardiacas de tamaño normal. No se identifican linfonodos mediastínicos aumentados de tamaño. Linfonodos axilares aumentados de tamaño.
Impresión: Los hallazgos descritos en el lóbulo inferior derecho pudieran estar en relación a una bronquiolitis infecciosa. Adenopatias axilares bilaterales.